TC de tórax
Descripción de hallazgos: Vía aérea principal permeable. No se observa focos de condensación. Bandas atelectásicas bibasales. Mínimo enfisema pulmonar centrolobulillar. No se identifica nódulos de carácter sospechoso. No se observa derrame pleural. Grandes vasos mediastínicos permeables y de calibre conservado. Corazón de tamaño normal. No se observa derrame pericárdico. No se identifica adenopatías mediastínicas ni hiliares. Esqueleto torácico sin lesiones destructivas.
Impresión: Sin evidencias de diseminación secundaria.